Hallazgos: Tráquea y bronquios principales permeables, de calibre conservado. Pulmones adecuadamente insuflados, sin focos de condensación. Banda atelectásica en LII. cicatriz retráctil en LSI. Se observan tres nódulos, uno calcificado de 3 mm y nódulos cisurales ovalados de 4 y 6 mm en la cisura menor y mayor derechas. Escasos quistes de aspecto enfisematoso. Tronco de la arteria pulmonar de calibre levemente aumentado, mide 34 mm. Aorta de calibre conservado, con calcificaciones parietales. Linfonodos hiliares izquierdos levemente aumentados de tamaño. No se observan adenopatías mediastínicas. Corazón de tamaño normal. No se observa derrames pleural ni pericárdico. Estructura ósea sin hallazgos significativos.
Impresión: Nódulos pulmonares derechos de aspecto benigno. Signos de hipertension pulmonar.